Informe de TC de tórax

Hallazgos:
Árbol tráqueo-bronquial principal permeable. Grandes vasos mediastínicos de trayecto y calibre normal. Aorta ascendente mide 35 mm. Aorta descendente mide 26 mm. Tronco de la arteria pulmonar mide 28 mm. Pulmones bien insuflados, sin imágenes de condensación ni nódulos. No se observa derrame pleural. No se observa linfonodos mediastínicos mayores de 10 mm. Corazón de tamaño normal. Masa renal derecha de 11 x 11 cm

Impresión:
Sin evidencias macroscópicas de diseminación intratoracica del tumor renal.